Tomografía computada de tórax
Hallazgos: Árbol tráqueo-bronquial principal permeable. Grandes vasos mediastínicos de trayecto y calibre normal. Algunas placas ateromatosas calcificadas en arco aórtico y coronaria izquierda. Pulmones, sin imágenes de condensación ni nódulos mayores a 4 mm. No se observa derrame pleural. No se observa linfonodos mediastínicos aumentados de tamaño. Corazón de tamaño normal. Esqueleto óseo sin lesiones destructivas.